TC de tórax
Hallazgos: Árbol traqueobronquial principal permeable. Grandes vasos mediastínicos de trayecto normal. Leve dilatación del tronco en arteria pulmonar hasta 3.2 cm. Ateromatosis cálcica de pared aortica y de arterias coronarias. Enfermedad pulmonar difusa con extensos signos de fibrosis, caracterizado por bronquiectasias y bronquioelectasias por tracción, retículo intralobulillar y panalización de predominio en los segmentos basales y posteriores. Opacidades en vidrio esmerilado bilateral que se ubica tanto en las zonas de fibrosis como en zonas sin evidente compromiso intersticial. En las bases adopta un leve patrón en mosaico y existe un respeto relativo de los senos costofrénicos. No se observan imágenes de condensación. No se observa derrame pleural ni neumotórax. Adenopatías mediastínicas paratraqueales y en ventana aórto-pulmonar de hasta 2 cm. que posiblemente están en el contexto de la enfermedad intersticial. Corazón de tamaño normal.
Impresión: Enfermedad pulmonar difusa con extensa fibrosis. El patrón de distribución y el mosaico no es característico de UIP. En el diagnóstico diferencial cabe mencionar una variedad fibrosa de NSIP y Neumonitis por hipersensibilidad crónica. Adenopatías mediastínicas. Aumento de calibre de la arteria pulmonar.